Informe de TC de tórax
Hallazgos: Han aparecido 5 opacidades focales de distribución peribroncovascular, algunas nodulares bien definidas y otras con atenuación en vidrio esmerilado de contornos difuminados. Al menos 6 lesiones focales previas han aumentado de tamaño. Las restantes lesiones focales pulmonares no presentan variaciones. Persisten las imágenes de impactación mucosa en bronquios subsegmentarios en ambos campos pulmonares. No han aparecido linfonodos mediastínicos aumentados de tamaño. Las estructuras vasculares mediastínicas no presentan alteraciones, salvo algunas placas calcificadas en las paredes aórticas. Cámaras cardiacas de tamaño normal.
Impresión diagnóstica: Enfermedad pulmonar multifocal de distribución peribronquial, con aparición de nuevas lesiones y aumento de tamaño de algunas lesiones previas. Considerar la posibilidad de desorden linfoproliferativo (MALT)